Hallazgos: Árbol traqueo-bronquial principal permeable. Dos pequeños nodulillos peribronquiolares en vidrio esmerilado de 3 mm en el segmento anterior del LSD, (imágenes 112 y 124), inespecíficos. No se observa nódulos sospechosos. No se identifica imágenes de condensación, derrame pleural ni neumotórax. Mínimo enfisema paraseptal. Corazón de tamaño normal. Pericardio sin alteraciones. Grandes vasos mediastínicos de trayecto y calibre normales. Ateromatosis cálcica en el arco aórtico, origen del tronco braquiocefálico y aorta descendente. No se observa linfonodos mediastínicos aumentados de tamaño. Esqueleto torácico sin lesiones traumáticas ni infiltrativas evidentes.
Impresión: Mínimo enfisema pulmonar. Ateromatosis aórtica.